Tomografía computada de tórax

Hallazgos:
Tráquea y bronquios principales permeables. Persisten los nódulos en vidrio esmerilado de 6 y 10 mm en el lóbulo superior derecho (imagen 82 y 97 respectivamente). El nódulo sólido de 5 mm del lóbulo inferior derecho, sin cambios (imagen 174). No han aparecido otros nódulos sospechosos ni focos de condensación. Enfisema centrolobulillar bilateral sin cambios. No hay engrosamiento ni derrame pleural. Grandes vasos mediastínicos de calibre y trayecto conservado. Placas de ateromas cálcicos en el cayado aórtico. Reservorio de quimioterapia en la región pectoral derecha. Presenta una disminución del calibre de la vena yugular distal derecha en relación al trayecto de su catéter. Su extremo distal se encuentra ubicado en la VCS, la que se aprecia permeable. Corazón de tamaño normal. Persiste el nódulo de 18 mm bien delimitado, parcialmente calcificado, con una base de implantación ancha adherida a la pared anterior de la aurícula izquierda. No se identifican adenopatías hiliares, mediastínicas ni axilares. Tiroides de tamaño normal con nódulos a derecha. Fractura consolidada del 10º arco costal anterior derecho. No se identifican otras lesiones óseas traumáticas ni destructivas.

Impresión:
Nódulos pulmonares derechos sin cambios significativos respecto a control previo. Nódulo sólido de la aurícula izquierda sin cambios. Enfisema pulmonar.